TC DE TÓRAX
DESCRIPCIÓN DE HALLAZGOS: Artefacto por movimiento respiratorio y cardíaco, que degrada la calidad de imagen. Árbol traqueo-bronquial principal permeable. Divertículo traqueal. Tapones mucosos en los bronquios segmentarios basales de los lóbulos inferiores. Focos de condensación parcheados en los lóbulos inferiores, mayor a derecha, con distribución peribrincovascular, asociado a engrosamiento de paredes bronquiales. Pequeños focos de relleno alveolar y vidrio esmerilado en el segmento anterior del lóbulo superior derecho y lateral del lóbulo medio. Nódulos centrolobulillares, algunos con distribución en “árbol en brote” y pequeño foco de relleno alveolar en el segmento posterior del lóbulo superior derecho. No se observa nódulos sospechosos. Derrame pleural leve a derecha y laminar a izquierda. Pericardio fino. Corazón aumentado de tamaño de forma global. Grandes vasos de trayecto normal. Ateromatosis cálcica de aorta, vasos supraaórticos y arterias coronarias. Linfonodo paratraqueal inferior derecho de 10 mm. No se observa otros linfonodos mediastínicos ni hiliares aumentados de tamaño. Esqueleto torácico sin lesiones infiltrativas evidentes. Aumento de cifosis dorsal y cambios degenerativos multisegmentarios. Quistes renales bilaterales. Imagen focal hipodensa hepática en el segmento IV, que podría corresponder a quiste.
IMPRESIÓN DIAGNÓSTICA: Focos de condensación bilaterales y signos de bronquiolitis en el lóbulo superior derecho, de aspecto inflamatorio - infeccioso. Derrame pleural bilateral, leve a derecha y laminar a izquierda. Cardiomegalia. Ateromatosis cálcica aortocoronaria.